Informe de TC de tórax
Descripción de hallazgos: Se obtiene contraste adecuado de la arteria pulmonar y sus ramas. El tronco de la arteria pulmonar se observa dilatado (3,5 cm). No se identifica defectos de llene sugerentes de trombo. Cámaras cardiacas aumentadas de tamaño a expensas de cámaras izquierdas fundamentalmente. Abundantes septos engrosados en ambos campos pulmonares asociado a algunos focos de ocupación del espacio aéreo y vidrio esmerilado. Signos de edema del intersticio axial y periférico. Derrame pleural bilateral con algún grado de encapsulamiento a izquierda por el tipo de posición que presenta. Abundantes placas cálcicas en las paredes aórticas. Hay calcificaciones en arterias coronarias.
Impresión: Examen negativo para tromboembolismo pulmonar. Signos sugerentes de edema pulmonar secundario a falla cardiaca.